HALLAZGOS: Tráquea y bronquios principales permeables. No se observa condensación ni nódulos pulmonares sospechosos. Superficies pleurales lisas. Corazón de tamaño normal. Pericardio sin alteraciones. Grandes vasos mediastínicos de calibre conservado, permeables. No se identifica linfonodos mediastínicos aumentados de tamaño. No se visualiza lesiones óseas destructivas.
IMPRESIÓN: Examen sin hallazgos patológicos.